TC de tórax

Hallazgos:
Disminución significativa de tamaño de las adenopatías axilares, cervicales inferiores y mediastínicas visualizadas en estudio previo. A modo de ejemplo una adenopatía cervical izquierda que medía 28 mm actualmente mide 18 mm y una adenopatía paratraqueal izquierda de 19 mm, mide 14 mm. La adenopatía subcarinal que medía 12 mm en su diámetro menor actualmente mide 8 mm. Parénquima pulmonar de estructura normal, sin nódulos. Superficies pleurales normales. Grandes vasos de configuración y calibre normal. Placas calcificadas en aorta y arterias coronarias. Pericardio sin alteración. Exostosis de sexta y séptima costilla derecha. Cateter de quimioterapia en vena cava superior.

Impresión:
Disminución significativa de tamaño de las adenopatías axilares, cervicales inferiores y mediastínicas.